HALLAZGOS:
Artefacto de movimiento, que degrada la calidad de la imagen. Árbol traqueo-bronquial principal permeable. Pulmones hipoinsuflados, con foco de condensación total y broncograma aéreo en el lóbulo inferior derecho. Foco de condensación parcial en lóbulo inferior izquierdo. Superficies pleurales y pericardio sin alteraciones. Corazón aumentado de tamaño. Grandes vasos mediastínicos de trayecto y calibre normales. No se observan linfonodos mediastínicos aumentados de tamaño. Esqueleto torácico sin lesiones.

IMPRESIÓN:
Foco de condensación que compromete la totalidad del lóbulo inferior derecho y parial en el lóbulo inferior izquierdo.